Antecedentes: Nódulo pulmonar. Obs metástasis. Schwanoma cervical localmente agresivo.
Descripción de hallazgos: Tráquea y bronquios permeables, de calibre conservado. Ascenso del hemidiafragma izquierdo. Condensación en el segmento basal lateral y posterior del lóbulo inferior izquierdo. Leve derrame pleural izquierdo. Banda atelectásica basales posteriores derechas. Nódulo basal derecho de 2,8 cm medio de la ventana mediastínica, con densidad en rango sólido.
Impresión diagnóstica: Aorta torácica y arteria pulmonar de calibre conservado. Corazón de tamaño normal. Lesión nodular de 3 x 2,2 cm de diámetro la ventana aortopulmonar. Masa de partes blandas adyacente a la aorta descendente en relación al nódulo previamente descrito, de 3,5 x 2,6 cm. También se observa un nódulo superior izquierdo, contactando el mediastino de 13 mm. Imagen alargada de baja densidad en el mediastino posterior, lateralizada a derecha, de contornos parcialmente delimitados, que ensancha el pedículo y que se relaciona con el canal raquídeo. Estructura ósea sin lesiones destructivas o infiltrativas. Nódulo axilar izquierdo de 19 mm. Gran masa cervical inferior izquierda. Impresión: Nódulos basal derecho que puede corresponder a una lesión neurogénica en el contexto de su enfermedad de base. Nódulo y masa para-aórtica izquierda. Imagen de partes blandas alargada mediastínica posterior derecha, concordante con el antecedente de neurofibromatosis. Condensación en el lóbulo inferior izquierdo. Leve derrame pleural izquierdo.